Informe de TC de tórax
Hallazgos: Árbol traqueo-bronquial principal permeable. Discreto enfisema pulmonar paraseptal en lóbulo superior derecho. Foco de condensación asociado a vidrio esmerilado circundante, que compromete principalmente el segmento superior y basal lateral del lóbulo inferior derecho. No se observan áreas de cavitación. Nódulos centrolobulillares con patrón morfológico de árbol en brote, en segmentos anterior y apical del lóbulo superior derecho, sugerente de bronquiolitis infecciosa. No se identifican nódulos sospechosos. Superficies pleurales y pericardio sin alteraciones. Corazón de tamaño normal. Grandes vasos mediastínicos de trayecto y calibre normales. Ateromatosis aortocoronaria y de vasos supraaórticos. No se observan linfonodos mediastínicos aumentados de tamaño. Cambios degenerativos de la columna dorsal. Incidentalmente se observa disminución difusa de la densidad hepática
Impresión diagnóstica: Foco de condensación en el lóbulo inferior derecho, de probable origen infeccioso, asociado a signos de bronquiolitis del lóbulo superior ipsilateral, que impresionan en similar contexto. Enfisema pulmonar leve. Ateromatosis aortocoronaria vasos supraaórticos. Esteatosis hepática.